Hallazgos: Prótesis tubular valvulada aórtica con anillo metálico y cambios post quirúrgicos periaórticos sin cambios. En el control actual se ha definido una colección mediastínica retroesternal con densidad líquida y escasas burbujas aéreas, que mide aproximadamente 31 x 29 mm en sus diámetros axiales principales por 59 mm en el plano cefalocaudal. En su aspecto cefálico presenta un trayecto de hacia el plano epidérmico por sobre el nivel del manubrio esternal. Hacia caudal contacta el pericardio, el cual se observa levemente engrosado, aunque sin cambios significativos respecto al estudio previo. Significativa disminución del neumomediastino, persistiendo solo escasas burbujas aéreas. Tráquea y bronquios principales permeables. No han aparecido nuevas imágenes de condensación. Disminución del derrame pleural bilateral y de las condensaciones de aspecto atelectásico bibasales. Actualmente se observan atelectasias de los segmentos basales izquierdos y subsegmentaria basales derechas. Corazón aumentado de tamaño. No se identifican adenopatías mediastínicas.
Impresión: Control postquirúrgico, donde se ha definido una colección con densidad líquida retroesternal. Disminución del derrame pleural bilateral y de las condensación bibasales de aspecto atelectásico. Resto del estudio no muestra cambios significativos.